TOMOGRAFÍA COMPUTADA DE TÓRAX

HALLAZGOS:
Tráquea y bronquios permeables, de calibre normal. Parénquima pulmonar de estructura conservada, sin focos de condensación ni nódulos. Granuloma calcificado en el lóbulo superior derecho. No se observa derrame pleural. Grandes vasos de trayecto y calibre conservado. Corazón de tamaño normal. Pericardio sin alteraciones. Linfonodos hiliares y mediastínicos normales.

IMPRESIÓN DIAGNÓSTICA:
Examen sin hallazgos sugerentes de diseminación secundaria en el tórax.